TC DE TÓRAX

HALLAZGOS:
Tráquea y bronquios permeables, de calibre conservado. Nódulo de 3 mm. en el lóbulo medio (imagen 90). Nódulo de 4 mm. en el lóbulo inferior izquierdo (imagen 81) y de 3 mm. basal izquierdo (imagen 113). No se observan focos de condensación. Grandes vasos del mediastino de trayecto y calibre conservado. Corazón de tamaño normal. No se observan adenopatías hiliares o mediastínicas. Linfonodos paracardíacos levemente aumentados de tamaño, el mayor de ellos de 8 mm. Várices esofágicas. No se observan lesiones óseas.

IMPRESIÓN DIAGNÓSTICA:
Pequeños nódulos pulmonares de naturaleza indeterminada. Adenopatías para-cardíacas.